Tomografía computada de tórax

Hallazgos:
Atelectasia global del pulmón derecho, con amputación del bronquio fuente por masa central hipodensa de 3,4 cm. Derrame pleural derecho masivo, asociado a imágenes de engrosamiento irregular de la pleura parietal. Disminución del tamaño pulmonar izquierdo, con banda atelectásica basal. Nódulo de 4 mm en el vértice del pulmón izquierdo Adenopatías mediastínicas paratraqueal inferior derecho y subcarinal. Adenopatía paraaórtica e hiliar izquierda, esta ultima de 15 mm. Corazón de tamaño normal. Derrame pericárdico moderado. Lesiones focales osteoblasticas en el cuerpo vertebral L! y cuerpo del esternón. Lesiones focales hepáticas nodulares.

Impresión:
Atelectasia del pulmón derecho por masa obstructiva central. Imágenes compatibles con enfermedad metastásica (pleural, mediastínica, osea y hepática).